Descripción de hallazgos:
Árbol tráqueo-bronquial principal permeable. Grandes vasos mediastínicos de trayecto normal. Tronco de la arteria pulmonar mide 30 mm. Arterias pulmonares derecha e izquierda de calibre aumentado miden 27 y 25 mm respectivamente. Pulmones bien insuflados, sin imágenes de condensación ni nódulos. Lobectomía superior derecha. Derrame pleural marginal derecho. No se observa linfonodos mediastínicos aumentados de tamaño. Clips quirúrgicos en el hilio derecho. Corazón de tamaño normal. Calcificaciones parietales aórticas y de arterias coronarias Esqueleto óseo sin lesiones de aspecto agresivo. Fracturas costales derechas consolidadas. Alambres de esternotomía alineados. Hernia hiatal. Nódulo suprarrenal izquierdo de 13 mm sin cambios de tamaño o morfología.

Impresión diagnóstica:
Lobectomía superior derecha. Derrame pleural derecho marginal. Nódulo suprarrenal izquierdo sin cambios. Leve aumento de calibre de la arteria pulmonar.